Descripción de hallazgos:
Árbol traqueo-bronquial principal permeable. Pulmones sin imágenes de condensación. Algunas opacidades en vidrio esmerilado en la región posterior del lóbulo inferior derecho. Tenues focos de vidrio esmerilado peribroncovasculares en los segmentos medial del lóbulo medio y basal anteromedial del lóbulo inferior izquierdo. Nódulos sólidos subpleurales de 6 y 4 mm ubicados en el lóbulo superior derecho y en el segmento superior de lóbulo inferior izquierdo (imágenes 65 y 156). Otro nódulo de 3 mm peribroncovascular en el segmento basal lateral del lóbulo inferior derecho (imagen 188), todos no visibles en estudio previo. Superficies pleurales y pericardio sin alteraciones. Corazón de tamaño normal. Ateromatosis aortocoronaria. Calcificaciones en el plano valvular aórtico. No se observa linfonodos mediastínicos ni hiliares aumentados de tamaño. Esqueleto torácico sin lesiones ni destructivas ni infiltrativas evidentes. Reservorio de quimioterapia pectoral izquierdo con catéter con extremo distal en el tronco venoso innominado. Inmediatamente distal al catéter se observa una disminución de calibre de la vena braquiocefálica. Masa de partes blandas cervical inferior derecha, asociada a adenopatías supraclaviculares de hasta 14 mm, con algunas burbujas de gas.

Impresión:
Focos de vidrio esmerilado bilaterales, que pueden ser de origen inflamatorio. Se sugiere controlar. Nódulos pulmonares bilaterales, indeterminados, no presentes en estudio previo. Ateromatosis aortocoronaria. Masa adenopática cervical inferior derecha.